TC de tórax

Hallazgos:
Árbol traqueo-bronquial principal permeable. Pulmones adecuadamente insuflados, sin imágenes de condensación. Presencia de nódulos calcificados derechos de hasta 5 mm, y calcificaciones lineales parenquimatosas, inespecíficas. Nódulo en vidrio esmerilado de 10 mm en el segmento superior del LID. Opacidades parenquimatosas cicatriciales y leve engrosamiento pleural apical bilateral. Corazón de tamaño normal. Calcificaciones cercano al ostium de la coronaria izquierda. Pericardio sin alteraciones. Grandes vasos mediastínicos de trayecto y calibre normales. Placas calcificadas parietales aórticas. No se observan linfonodos mediastínicos aumentados de tamaño. Esqueleto torácico sin lesiones.

Impresión diagnóstica:
Nódulos pulmonares derechos calcificados, benignos. Nódulo en vidrio esmerilado de aspecto inespecífico. Se sugiere controlar en 3 meses. Leves cambios cicatriciales apicales. Calcificaciones aorto-coronarias.